Tomografía computada de tórax

Hallazgos:
Tráquea y bronquios principales permeables. Ganglios hiliares calcificados a izquierda. Banda atelectásica en el segmento superior del lóbulo inferior izquierdo, con pequeño bronquiolito. Banda cicatricial con calcificaciones en el segmento apicoposterior del lóbulo superior izquierdo. Escasas imágenes de enfisema centrolobulillar. Nódulo pulmonar calcificado en el lóbulo inferior izquierdo de aspecto benigno. Grandes vasos mediastínicos de trayecto y calibre normales. Abundantes placas calcificadas las paredes aórticas. No se observa linfonodos mediastínicos aumentados de tamaño. Corazón de tamaño normal. Pericardio fino. Leve distensión y leve engrosamiento de las paredes en esófago proximal. Espondilosis dorsal.

Impresión:
Lesiones de aspecto residual en el pulmón izquierdo y enfisema leve. Ateromatosis aórtica. No se observa imagen sugerente de primario pulmonar. Leve engrosamiento de la pared del esófago proximal.